Tomografía computada de tórax
Hallazgos: Árbol tráqueo-bronquial principal permeable, con algunas secreciones en tráquea y bronquios fuentes. Pulmones sin imágenes de condensación ni nódulos sospechosos Leve enfisema paraseptal de predominio en lóbulos superiores. No se observa derrame pleural. No se observa linfonodos mediastínicos mayores de 10 mm. Grandes vasos mediastínicos de trayecto y calibre normales. Corazón de tamaño normal. Crecimiento del lóbulo tiroideo izquierdo hacia el mediastino superior en situación paratraqueal izquierda, hasta el nivel del origen del los troncos supraaórticos, con retraso de realce tras la administración de medio de contraste. Vesícula biliar con cálculo calcificado de 28 mm
Impresión diagnóstica: Bocio intratorácico. Enfisema pulmonar. Colelitiasis.